Descripción de hallazgos: Artefacto de movimiento. Vía aérea principal permeable. No se observan imágenes de condensación. No se observa derrame pleural ni neumotórax. Grandes vasos mediastínico de trayecto y calibre conservados. Corazón de tamaño normal. Calcificaciones en arterias coronarias. Linfonodos mediastínicos de tamaño normal. Hernia hiatal por deslizamiento. Engrosamiento parietal irregular del esófago distal que pudiera estar dado por estructuras venosas aumentadas de calibre.
Impresión diagnóstica: Ateromatosis cálcica de arterias coronarias. Hernia hiatal por deslizamiento. Várices en esófago distal.